TC de tórax

Hallazgos:
Tráquea y bronquios principales permeables. Engrosamiento de paredes bronquiales y fenómenos de impactación mucosas bilaterales. Secuelas de tuberculosis, con imágenes cavitadas de aspecto residual en ambos lóbulos superiores. Disminución de volumen pulmonar izquierdo y extensas bronquiectasias bilaterales, mayor a izquierda, algunas de ellas quísticas, con impactación mucosa. No se observa imágenes condensación. Algunas imágenes nodulares centrolobulillares, con distribución en “árbol en brote”, asociadas a tenue opacidad en vidrio esmerilado en el lóbulo inferior derecho. No se observa derrame pleural ni neumotórax. Engrosamiento pleural bilateral de predominio en lóbulos superiores, mayor a izquierda. Grandes vasos mediastínicos de trayecto y calibre conservado. Corazón de tamaño normal. No se observa linfonodos mediastínicos mayores de 10 mm. Glándula tiroides de aspecto heterogéneo, con algunas imágenes nodulares bilaterales de hasta 16 mm.

Impresión:
Secuelas de tuberculosis. Bronquiectasias bilaterales mayores a izquierda. Signos de bronquiolitis en lóbulo inferior derecho. Nódulos tiroideos bilaterales.